Informe de TC de tórax

Hallazgos:
Árbol tráqueo-bronquial principal permeable. Discreto engrosamiento de los bronquios segmentarios a nivel bilateral. No se identifican tapones mucosos. Pulmones bien insuflados. Se observan pequeños nódulos en vidrio esmerilado en ambos lóbulos superiores, menores de 4 mm, que muestran distribución centrolobulillar. Banda atelectásica lingular inferior y basal izquierda. No se identifican otros focos de condensación. Tampoco presencia de derrame pleural. Linfonodos mediastínicos de tamaño normal. Corazón de tamaño normal. Calcificaciones coronarias izquierdas. Grandes vasos mediastínicos de trayecto y calibre normal. Leve ateromatosis cálcica aórtica y del origen de la arteria subclavia izquierda. El estudio en ventana ósea no demuestra fracturas del esqueleto axial ni apendicular visible.

Impresión:
Algunos signos de bronquiolitis respiratoria. Correlacionar con antecedentes clínicos. Ateromatosis aorto - Coronaria.